TC DE TÓRAX

DESCRIPCIÓN DE HALLAZGOS:
Tráquea y bronquios permeables, de calibre normal. Enfisema pulmonar centro lobulillar mayor en lóbulo superiores. Persiste nódulo pulmonar de 5 mm en el lóbulo medio sin cambios y una opacidad nodular en el segmento posterior del lóbulo superior también sin variaciones. No se observan focos de condensación. Superficies pleurales normales. Grandes vasos de trayecto y calibre conservado. Corazón sin cambios. Linfonodos hiliares y mediastínicos normales.

IMPRESIÓN:
Nódulo pulmonar y opacidad nodular derecho sin cambios al comparar con estudio previo. Enfisema pulmonar.